Informe de TC de tórax

Antecedentes clínicos:
Cáncer de colon control. Se compara con examen de junio de 2018.

Descripción de hallazgos:
Vía aérea principal permeable. No se observa focos de condensación. Persisten los nódulos pulmonares bilaterales pequeños de hasta 4 mm y el nódulo sólido de 8 mm en el segmento basal lateral del lóbulo inferior derecho, sin cambios. No han aparecido otros nódulos. Leve dilatación bronquial cilíndrica en lóbulos inferiores asociada a menor densidad del parénquima y del número de las vasculares. No se observa derrame pleural. Grandes vasos mediastínicos permeables y de calibre normal. Reservorio subcutáneo derecho, con extremo distal de catéter en vena cava superior. Corazón de tamaño normal. No se observa adenopatías. No se observa lesiones óseas de carácter destructivo.

Impresión diagnóstica:
Estabilidad de los pequeños nódulos pulmonares bilaterales. Algunos signos de bronquiolitis constrictiva en los lóbulos inferiores.